Tomografía computada de tórax
Descripción de hallazgos: Vía aérea principal permeable. No se observa focos de condensación. Bandas atelectásicas en língula y segmento medial del lóbulo medio. No se identifica nódulos de morfología sospechosa. Superficie pleural lisa, sin derrame. Pequeñas hernias diafragmáticas posteriores con contenido adiposo, sin signos de complicación. Grandes vasos mediastínicos permeables y de calibre normal. Corazón de tamaño normal, no se observa derrame pericárdico. No se observaron adenopatías. Fractura cabalgada del segundo arco costal anterior izquierdo, con incipientes signos de consolidación. No se observa lesiones de carácter agresivo.
Impresión: Fractura costal izquierda.